Descripción de hallazgos: Examen técnicamente adecuado, con buena opacificación de la arteria pulmonar y sus ramas. No se observan defectos de llene en el árbol arterial pulmonar compatibles con trombos. Tronco de la arteria pulmonar de 24 mm de diámetro. Cámaras cardiacas de tamaño conservado, con relación VD/VI < 1. Grandes vasos mediastínicos sin alteraciones, con múltiples placas ateromatosas parcialmente calcificadas, no estenosantes. No se observan linfonodos mediastínicos aumentados de tamaño. Derrame pleural izquierdo, con escasa cantidad de líquido hemático, no es posible precisar su origen. Árbol traqueo-bronquial principal permeable. Pulmones parcialmente insuflados, sin imágenes de condensación ni nódulos sospechosos. Esqueleto torácico sin lesiones traumáticas ni destructivas evidentes. Se identifica gran aneurisma fusiforme de la aorta infrarrenal de hasta 86 mm de diámetro y 165 mm de extensión, nace inmediatamente inferior a las arterias renales y comprime parcialmente la arteria renal izquierda., con signos de rotura, caracterizados por rotura de la cara izquierda del aneurisma, parcialmente trombosado. Se evidencia retroneumoperitoneo para y perirrenal izquierdo, aunque sin signos de sangrado activo actual. Tronco celiaco y arteria mesentérica superior permeables, sin áreas de estenosis. Arteria mesentérica inferior permeable. Eje porto-espleno-mesentérico y venas hepáticas permeables. Vena cava inferior y venas iliacas comunes, iliacas internas e iliacas externas permeables, de calibre y trayecto normales, aunque parcialmente comprimidas por el aneurisma. Hígado de forma, tamaño y densidad normales, sin lesiones focales. Vía biliar de calibre normal. NO se visualiza vesícula biliar, clips quirúrgicos en el hilio hepático. Páncreas, bazo, riñones y glándulas suprarrenales de forma y tamaño normales. No se observa nefrolitiasis ni hidronefrosis. Vejiga poco distendida. Próstata de tamaño normal. Estómago poco distendido. Intestino delgado y colon de disposición y calibre normales. No se observan linfonodos retroperitoneales mayores a 10 mm.
Impresión: Hallazgos compatibles con aneurismas de la aorta abdominal infrarrenal, con signos de rotura y hemoretroperitoneo, sin evidencia de sangrado activo actual. Mínimo hemotórax izquierdo, de casusa no evidente.